Tomografía computada de tórax
Hallazgos: Adecuado contraste de arteria pulmonar y ramas segmentarias. Defectos de llene y dilatación de ramas arteriales para el segmento apical del lóbulo superior derecho y para los segmentos basales del lóbulo inferior izquierdo, compatibles con trombos extendiéndose a las ramas basales subsegmentarias, especialmente hacia la rama basal lateral. Arteria pulmonar de calibre normal. Cámaras cardiacas de tamaño normal, con relación VD/VI menor a 1. Foco de condensación basal posterior izquierdo, compatible infarto pulmonar o foco de hemorragia secundario al tromboembolismo . Árbol tráqueo-bronquial principal permeable. Grandes vasos mediastínicos de trayecto y calibre normal. Leve derrame pleural bilateral. No se observa linfonodos mediastínicos aumentados de tamaño. Múltiples imágenes densas en el lumen vesicular compatibles con cálculos.
Impresión diagnóstica: Tromboembolismo pulmonar bilateral sin signos de sobrecarga ventricular. Leve derrame pleural bilateral. Focos de infarto o hemorragia pulmonar basal izquierdo. Colelitiasis.